Tomografía computada de tórax

Hallazgos:
Examen con artefacto de movimiento, en estas condiciones. Árbol traqueo-bronquial principal permeable. Extenso compromiso pulmonar bilateral tanto periférico como peribroncovascular, caracterizado por vidrio esmerilado y condensación, el vidrio esmerilado predomina en regiones anteriores y superiores y las condensaciones hacia posterior y en las bases. Enfisema centroacinar y paraseptal, mayor a derecha. No se identifican nódulos sospechosos. Superficies pleurales y pericardio sin alteraciones. Corazón de tamaño normal. Grandes vasos mediastínicos de trayecto y calibre normales. Ateromatosis aortocoronaria y de vasos supraaórticos. No se identifican linfonodos mediastínicos mayores 10 mm. Esqueleto torácico sin lesiones de aspecto agresivo. En las porciónes visibles del abdomen se identifica disminución difusa de la densidad hepática.

Impresión diagnóstica:
Compromiso parenquimatoso pulmonar bilateral multifocal altamente sugerente de neumopatía COVID 19. Enfisema pulmonar. Ateromatosis aortocoronaria y de vasos supraaórticos. Esteatosis hepática.